TC de tórax

Hallazgos:
Tráquea y bronquios principales permeables. Grandes vasos de trayecto y calibre conservado. Pulmones adecuadamente insuflados. No se observan condensaciones. Engrosamiento intersticial de tipo reticular subpleural bilaterales de predominio en segmento posterior, se asocia a algunas bronquiectasias por tracción. Se observa algunas zonas parcheadas de atrapamiento aéreo. No se observa derrame pleural ni neumotórax. Nódulo sólido de 4 mm en segmento posterior del lóbulo superior derecho. Linfonodos mediastínicos aumentados de tamaño, el mayor de ellos paracardiaco de 18 mm. Corazón de tamaño conservado.

Impresión diagnóstica:
Adenopatías mediastínicas. Signos enfermedad pulmonar intersticial y patrón de atenuación en mosaico que puede estar en el contexto de una alveolitis extrínseca